Informe de TC de tórax
Hallazgos: Arbol tráqueo bronquial principal permeable. Tronco de la arteria pulmonar de calibre dentro de rangos normales. Escasas placas calcificadas en sus paredes. Linfonodos mediastínicos de tamaño dentro de rangos normales. Linfonodos calcificados subcarinales. Bandas atelectásicas en ambos lóbulos inferiores. No se observa foco de condensación. No se observa nódulos pulmonares. Cámaras cardíacas de tamaño dentro de rangos normales.
Impresión diagnóstica: Ateromatosis cálcica aórtica. Bandas atelectásicas de aspecto inespecífico en ambos lóbulos inferiores.